Informe de TC de tórax

Descripción de hallazgos:
Examen técnicamente adecuado, con buena opacificación de la arteria pulmonar y sus ramas. No se observan defectos de llene en el árbol arterial pulmonar compatibles con trombos. Tronco de la arteria pulmonar de 23 mm de diámetro. Cámaras cardiacas de tamaño conservado, con relación VD/VI < 1. Grandes vasos mediastínicos sin alteraciones. No se observan linfonodos mediastínicos aumentados de tamaño. Leve a moderado derrame pleural bilateral. Árbol traqueo-bronquial principal permeable. Condensación con componente atelectásico en los segmentos basales de ambos lóbulos inferiores, posiblemente secundario a la presencia de derrame pleural. Enfisema centrolobulillar bilateral. Esqueleto torácico sin lesiones. Tiroides de aspecto nodular, aumentada de tamaño en forma difusa, con extensión intratorácica y algunas calcificaciones gruesas en su espesor.

Impresión:
Examen sin evidencias de tromboembolismo pulmonar. Enfisema pulmonar Atelectasias bibasales asociada a leve a moderada cantidad de derrame pleural bilateral. Bocio intratorácico multinodular